TOMOGRAFÍA COMPUTADA DE TÓRAX

HALLAZGOS:
Vía aérea central, tráquea y bronquios principales, permeables. Respecto al examen previo disponible, tomografía computada del 17 de julio, ha aumentado el grado de consolidación del lóbulo inferior derecho, y ha aumentado también el derrame pleural bilateral. La lesión cavitada en el segmento medial del lóbulo medio actualmente tiene un diámetro de 28 mm. v/s 35 mm. del estudio previo, y no se han agregado nuevas lesiones cavitadas. Se ha hecho más evidente engrosamiento difuso de las paredes de los septos interlobulillares, e intersticio peribronquiales especialmente en lóbulos superiores. Aorta de arteria pulmonar de calibre normales. Corazón aumentado de tamaño y forma global, derrame pericárdico laminar.

IMPRESIÓN:
Lesión cavitada del lóbulo medio compatible con un absceso pulmonar, de leve menor tamaño que en estudio previo. Ha aumentado el derrame en las bases pulmonares, así como consolidación especialmente lóbulo inferior derecho, y signos de edema pulmonar intersticial, con respecto al estudio previo.